Tomografía computada de tórax

Hallazgos:
Examen técnicamente adecuado, con opacificación apropiada de la arteria pulmonar y sus ramas. Se observan los trombos en la circulación arterial pulmonar, en las mismas ubicaciones descritas. No han aparecido nuevos defectos de llenado. Tronco de la arteria pulmonar de 26 mm de diámetro. Cámaras cardiacas de tamaño conservado, con relación VD/VI < 1. Aorta y vena cava superior de calibre normal. Leve ateromatosis aórtica y coronaria. Árbol traqueo-bronquial principal permeable. Tubo endotraqueal a 25 mm de la carina. Persisten las opacidades pulmonares bilaterales con similar distribución que en el estudio previo, sin embargo, con mayor densidad y tendencia a la condensación, lo que supone mayor ocupación del espacio aéreo. Se asocia a retículo intralobulillar bilateral. En el LII persiste un foco de condensación más homogéneo con leve menor tamaño. No se observan evidentes imágenes de fibrosis. Ha aparecido leve derrame pleural bilateral, mayor a derecha, que ocupa menos del 20% del volumen de cada hemitórax. No se observa derrame pericárdico. Linfonodos mediastínicos de tamaño normal. Resto del estudio sin nuevos hallazgos relevantes que consignar.

Impresión:
Tromboembolismo pulmonar conocido, sin evidencia de nuevos trombos. Neumonía COVID-19 con evolución a mayor densidad de las opacidades pulmonares y condensación pulmonar. Persistencia de una condensación homogénea del lóbulo inferior izquierdo, de leve menor tamaño, que puede estar relacionado con el TEP o con una infección sobreagregada. Leve derrame pleural bilateral que no estaba presente previamente. Mínima ateromatosis aórtica y coronaria. Resto del estudio sin cambios significativos.